Informe de TC de tórax
Hallazgos: Vía aérea central permeable. Alteración difusa de arquitectura pulmonar caracterizado por opacidad reticulares y en vidrio esmerilado, de distribución tanto peribroncovascular como periférica, con predominio basal, y que se asocia a bronquiectasias por tracción, sin panal. Corazón aumentado de tamaño, engrosamiento y calcificación de la válvula mitral, dilatación severa de aurícula izquierda y venas pulmonares, y moderada de cavidades derechas. Aorta torácica de calibre normal. Arteria pulmonar dilatada a 30 mm. Adenopatía mediastínica subcarinal inespecífica. Dilatación leve difusa del esófago torácico. Sutura de alambre del esternón con consolidación ósea madura.
Impresión diagnóstica: Enfermedad pulmonar difusa con elementos de de fibrosis, y patrón no consistente con UIP, podría ser secundaria a colagenopatía. Signos de estenosis mitral, e hipertensión pulmonar.